Tomografía computada de tórax
Hallazgos: Vía aérea central permeable. Ha disminuido significativamente la opacidad de relleno alveolar con respecto a estudio previo, opacidad residual en la región central del lóbulo superior derecho sin cavitaciones. No observo nuevas opacidades pulmonares. Derrame pleural ha disminuido significativamente, de modo que no se observa derrame a derecha y a izquierda este es leve. Drenaje multi propósito en la cavidad pleural posterior e inferior derecha. Corazón y vasos mediastínicos de calibre normal, calcificación moderada de la aorta torácica y arterias coronarias. Vía venosa por yugular derecha, con extremo en vena cava superior. Sonda enteral por esófago torácico con extremo a nivel del estómago. Fracturas parcialmente consolidadas de arcos anterolaterales quinto, sexto y séptimo a derecha.
Impresión: Significativa disminución del patrón de relleno alveolar multifocal con respecto al estudio previo, asociado a disminución del derrame pleural. Ateromatosis aortocoronaria. Fracturas costales derechas.